TC de tórax
Hallazgos: Se compara con tomografía computada del 22.10.2010. A las lesiones pulmonares fibroretráctiles bilaterales, se han sumado condensaciones periféricas en língula, lobulo medio, segmento anterior del lobulo superior derecho y segmento basal anteromedial del lobulo inferior izquierdo, con estructuras bronquiales dilatadas y tortuosas. El nódulo subpleural del lobulo medio se ha transformado en un foco de condensación lobulillar, formando parte de los focos de condensación antes descritos. Nódulo subpleural de 4 mm en el segmento superior del lobulo inferior derecho, sin cambios. Árbol traqueo-bronquial principal permeable. Grandes vasos mediastínicos de trayecto y calibre normal. Calcificaciones parietales en la aorta. Corazón de tamaño normal. Calcificaciones en arterias coronarias. Algunos linfonodos mediastínicos han aumentado discretamente de tamaño con respecto a examen previo. Cámaras cardíacas de tamaño normal.
Impresión: Las condensaciones pulmonares periféricas que han aparecido pueden corresponder a focos de neumonia organizada como manifestación de toxicidad a fármacos.